Descripción de hallazgos:
Vía aérea principal permeable. El nódulo sólido peribroncovascular del segmento basal anteromedial del lóbulo inferior izquierdo ha disminuido de tamaño, mide 9 mm y medía 15 mm. Sus contornos son mal definidos y se observan opacidades lineales radiadas adyacente. No se observan focos de condensación. Atelectasias subsegmentarias basales izquierdas. Engrosamiento pleural asociado a atelectasia basal posterior izquierdo residual, sin cambios. No se observa derrame pleural ni pericárdico. Grandes vasos mediastínicos permeables de trayecto normal. Flap de disección aórtica conocido estable, sin variaciones en su extensión torácica ni hacia los troncos supraaórticos. Aorta torácica descendente sin cambios significativos de calibre. Cambios postquirúrgicos de reemplazo valvular aórtico. Corazón de tamaño normal. No se observa adenopatías. Esqueleto torácico sin lesiones infiltrativas. Alambres de esternotomía continuos. Reservorio de quimioterapia y catéter venoso central sin cambios de posicionamiento.

Impresión diagnóstica:
Disminución de tamaño del nódulo del lóbulo inferior izquierdo. Resto del examen sin variaciones.